Informe de TC de tórax

Hallazgos:
Árbol traqueo-bronquial principal permeable. Pulmones con opacidades parcheadas en vidrio esmerilado, bilaterales y periféricas, que compromete los segmentos lingulares y ambos lóbulos inferiores con leve predominio en estos últimos. No se identifican nódulos pulmonares mayores de 5 mm de diámetro. No se identifica derrame pleural. Pericardio sin alteraciones. Corazón de tamaño normal. Prótesis valvular mitral. Ateromatosis mixta aórto-coronaria. Grandes vasos mediastínicos de trayecto y calibre normales. Tronco arteria pulmonar de 21 mm de diámetro. Linfonodos mediastínico paratraqueal inferior derecho aumentado de tamaño de 10 mm, resto los linfonodos mediastínicos prominentes. Esqueleto torácico sin lesiones traumáticas ni destructivas evidentes. Alambres de esternotomía impresionan continuos.

Impresión:
Neumonía multifocal con hallazgos altamente sugerentes de neumonía por CoVID-19 Adenopatía paratraqueal inferior derecho. Ateromatosis aórtico coronario.